Informe de TC de tórax
Descripción de hallazgos: Árbol traqueo-bronquial principal permeable. Múltiples nódulos sólidos en ambos campos pulmonares, siendo los mayores de 15 mm en segmento posterior de LSD (imagen 114), 10 mm en segmento medial de LM (imagen 180) y de 8 mm en segmento anterior de LSD (imagen 83). A izquierda los de mayor tamaño se ubican en segmento ápico-posterior de LSI 9 mm (imagen 55), de 8 mm en segmento superior de LII (imagen 130) y de 8 mm en segmento posterior de LII (imagen 207). Extensa atelectasia pasiva en ambas bases pulmonares, coronaria tumefacta y de menor densidad en lóbulo inferior derecho, que probablemente representa nódulo. No se observa derrame pleural ni pericárdico. Superficie pleural y pericárdica sin alteraciones. Corazón de tamaño normal. Grandes vasos mediastínicos de trayecto y calibre normal. Adenopatía cervical inferior izquierda de 27 mm. Prótesis biliar con extremo proximal en conducto hepático derecho y una segunda prótesis en conducto hepático común con extremo distal insinuado en duodeno. Clips de colecistectomía. Porciones visibles de páncreas y bazo sin lesiones. Bazo mide de 12,5 mm de diámetro mayor. Neumoperitoneo leve residual. Esqueleto torácico sin lesiones traumáticas ni infiltrativas.
Impresión: Nódulos pulmonares y adenopatía cervical baja izquierda, compatibles con implantes secundarios. Atelectasias bibasales. Esplenomegalia. Leve neumoperitoneo residual en contexto postquirúrgico reciente.